Informe de TC de tórax
Descripción de hallazgos: Tráquea y bronquios principales permeables. Se ha retirado tubo traqueal. Leve neumotórax derecho, sin cambios. Tubo de drenaje pleural con extremo distal en la región anterior del espacio pleural del lóbulo superior derecho. Atelectasia parcial del lóbulo inferior derecho y lóbulo medio, sin cambios. Tráquea y bronquios principales permeables. Tubo traqueal con extremo distal a 41 mm de la carina. Leve neumotórax derecho. Tubo de drenaje pleural con extremo distal en la región anterior del espacio pleural del lóbulo superior derecho. Atelectasia parcial de los lóbulos inferiores y del lóbulo medio. Atelectasia basal izquierda. Leve derrame pleural bilateral, de menor cuantía a izquierda que en estudio previo. Catéter pigtail en ambas bases pleurales. No se observa derrame pericárdico. Corazón de tamaño normal. Grandes vasos mediastínicos de trayecto y calibre normales. Ateromatosis cálcica de la raíz aórtica, arco aórtico y aorta descendente. Placas no calcificadas de aspecto vulnerable en la aorta descendente. Linfonodos mediastínicos paratraqueales derechos de hasta 10 mm.. No se observa colecciones mediastínicas. Sonda enteral que ingresa por esofagostomía cervical lateral izquierda, con extremo distal avanzado a abdomen. Dos tubos de drenaje subxifoideos a con extremo distal en el tercio inferior del mediastino medio, paraesofágicos derechos. Esqueleto torácico sin lesiones traumáticas ni destructivas.
Impresión: Leve hidroneumotórax derecho, sin cambios significativos. Derrame pleural izquierdo leve, de menor cuantía que en estudio previo. Atelectasia parcial del lóbulo inferior derecho y lóbulo medio.